TC DE TÓRAX
HALLAZGOS: Árbol traqueo-bronquial principal permeable. No se observa focos de condensación. Nódulo sólido de 6 mm en segmento basal posterior del lóbulo inferior izquierdo (imagen 175). Opacidad nodular subsólida de 8 mm en el segmento superior del lóbulo inferior izquierdo (imagen 138). Signos de enfermedad pulmonar intersticial caracterizada por retículo de distribución periférica, sin claro gradiente craneocaudal, mayor en lóbulo superior derecho, asociado a escaso vidrio esmerilado y bronquiolectasias por tracción. No se observa panal. Superficies pleurales y pericardio sin alteraciones. Corazón de tamaño normal. Calcificación del anillo mitral. Calcificación de arterias coronarias. Grandes vasos de trayecto y calibre normales. Ateromatosis cálcica en la raíz aórtica y aorta descendente. No se observa linfonodos mediastínicos aumentados de tamaño. Linfonodos mediastínicos e hiliares calcificados. Esqueleto torácico sin lesiones traumáticas ni destructivas. Hernia hiatal con ascenso del fondo y cuerpo gástrico a la cavidad torácica.
IMPRESIÓN: Signos de enfermedad pulmonar intersticial, con elementos de fibrosis, con patrón de posible UIP. Nódulo y opacidad nodular pulmonares izquierdas de naturaleza indeterminada. Hernia hiatal por deslizamiento. Ateromatosis aorto-coronaria.